INFORME DE TC DE TÓRAX

HALLAZGOS:
Examen técnicamente adecuado, con buena opacificación de la arteria pulmonar y sus ramas. Se observa un defecto de llene en rama arterial para los segmentos basales del LID basal compatible con trombo. Tronco de la arteria pulmonar de 2,7 cm de diámetro. Cámaras cardiacas aumentadas de tamaño en forma global, aún cuando mantienen una relación VD/VI < 1. Grandes vasos mediastínicos sin alteraciones. Múltiples adenopatías mediastínicas e hiliares bilaterales confluentes de hasta 34 mm. Superficies pleurales y pericardio sin alteraciones. Árbol traqueo-bronquial principal permeable. Foco de rellene alveolar en segmento anterior del LSI. Algunas imágenes subpleurales aéreas en ambos ápices sugerentes de enfisema paraseptal. No se observan nódulos sospechosos. Derrame pleural bilateral leve a izquierda y moderado a derecha, asociado a condensación atelectasica. Esqueleto torácico sin lesiones.

IMPRESIÓN:
Signos de tromboembolismo pulmonar en rama arterial para los segmentos basales derechos. Focos de condensación en segmento anterior del LSI. Derrame pleural bilateral, mayor a derecha asociado a foco de condensación atelectasica. Múltiples adenopatías mediastínicas e hiliares bilaterales. Signos de enfisema paraseptal en ambos apices.